Informe de TC de tórax
Hallazgos: Vía aérea principal permeable. No se observa focos de condensación ni nódulos mayores de 4 mm. Atelectasias subsegmentarias en lóbulo medio y língula. No se observa derrame pleural. Banda parenquimatosa en la región apical derecha de aspecto residual. No hay representación del lumen de la vena yugular interna derecha en este estudio. Restantes vasos mediastínicos permeables, de calibre conservado. Corazón de tamaño conservado. Linfonodos mediastínicos normales. Reservorio subcutáneo pectoral derecho, con catéter con extremo distal en vena cava superior. Esqueleto torácico sin lesiones destructivas.
Impresión: Examen sin evidencia de diseminación de enfermedad de base. Signos de trombosis crónica de vena yugular interna derecha.